Hallazgos:
Tráquea y grandes bronquios permeables de calibre normal. Pulmones poco insuflados, atelectasia pasiva de segmentos basales de ambos lóbulos inferiores mayor a izquierda, con bronquios permeables. Opacidad en vidrio esmerilado y áreas pequeñas de consolidación que compromete lóbulo superior izquierdo, y en menor medida a lóbulo superior derecho y língula. Nódulo de 4 mm en lóbulo superior derecho ( imagen 132). Derrame pleural bilateral de leve cuantía, sin demostrarse realce de las hojas pleurales. Corazón y vasos mediastino de calibre y trayecto normal, no observo adenopatías mediastínicas. Sondas enterales por esófago torácico con extremo dirigido al abdomen. Vía venosa yugular derecha con extremo distal en aurícula derecha.

Impresión:
Leve derrame pleural bilateral, atelectasias basales asociadas. Focos en vidrio esmerilado de predominio en lóbulo superior izquierdo, de aspecto inflamatorio-infeccioso. Nódulo pulmonar de aspecto indeterminado.